Hallazgos: Árbol traqueo-bronquial principal permeable. Moderado neumotórax izquierdo Foco de condensación-atelectasia que compromete los segmentos basales izquierdos anteromedial y posterior. En el lóbulo medio se identifican pequeños nódulos centrolobulillares asociados a engrosamiento bronquial configurado un patrón de árbol en brote. No se observan nódulos sospechosos mayores de 3mm. Pericardio sin alteraciones. Corazón de tamaño normal. Grandes vasos mediastínicos de trayecto y calibre normales. No se observan linfonodos mediastínicos aumentados de tamaño. Tejido tímico en mediastino anterior. Esqueleto torácico sin lesiones traumáticas ni infiltrativas evidentes.
Impresión: Moderado neumotórax izquierdo. Condensación - atelectasia basal izquierda y signos de bronquiolitis del lóbulo medio, hallazgos que pueden estar en el contexto de un cuadro infeccioso- inflamatorio.